Antecedentes: Obs compromiso infeccioso.
Descripción de hallazgos: Tráquea y bronquios permeables. No se observan focos de condensación o nódulos mayores de 4 mm. Superficies pleurales normales. Aorta torácica y arteria pulmonar de calibre conservado. Corazón de tamaño normal. No se observan linfonodos mediastínicos e hiliares aumentados de tamaño. Linfonodos cervicales inferiores y axilares normales. Estructura ósea sin lesiones destructivas o infiltrativas.
Impresión: Examen sin hallazgos sugerentes de compromiso infeccioso en el tórax.